TC de tórax
Hallazgos: Árbol traqueo-bronquial principal permeable. Tenues opacidades en vidrio esmerilado peribroncovasculares en el segmento basal anterior del lóbulo inferior izquierdo, inespecíficas, pudieran ser hipoventilatorias. No se observan imágenes de condensación ni nódulos sospechosos. Superficies pleurales y pericardio sin alteraciones. Corazón de tamaño normal. Grandes vasos mediastínicos de trayecto y calibre normales. No se observan linfonodos mediastínicos aumentados de tamaño. No se observan lesiones óseas de aspecto agresivo. Extensa calcificación vesicular.
Impresión: Sin hallazgos de significado patológico en el tórax.